Informe de TC de tórax

Hallazgos:
Árbol tráqueo-bronquial principal permeable. Grandes vasos mediastínicos de trayecto y calibre normal. Pulmones bien insuflados, sin nódulos. Focos de Condensación en el lóbulo inferior derecho que compromete el segmento superior, basal posterior y lateral, y en el lóbulo inferior izquierdo que compromete los segmentos posterior y lateral basales, con componente atelectásico Moderado derrame pleural bilateral. No se observa linfonodos mediastínicos aumentados de tamaño. Corazón de tamaño normal. Catéter venoso yugular derecho con extremo distal insinuado en aurícula derecha. Sonda enteral con extremo distal en abdomen.

Impresión:
Moderado derrame pleural bilateral, asociado a condensaciones atelectásicas bibasales. No es posible descartar cuadro infeccioso.